TC de tórax

Hallazgos:
Árbol traqueo-bronquial principal permeable. No se observa focos de condensación ni nódulos pulmonares sospechosos. Leve enfisema centrolobulillar bilateral. Atelectasia subsegmentaria de la língula. Superficie pleural y pericárdica sin alteraciones. Corazón de tamaño normal. El tronco de la arteria pulmonar mide 21 mm. Grandes vasos mediastínicos de calibre y tamaño normal. No se observa linfonodos mayores de 10 mm. Linfonodo retrocrural izquierdo de 6 mm. En el esqueleto axial no se observan lesiones traumáticas ni destructivas.

Impresión:
Leve enfisema centrolobulillar.